Informe de TC de tórax

Hallazgos:
Árbol tráqueo-bronquial principal permeable. Grandes vasos mediastínicos de trayecto y calibre normales. Bandas atelectásicas en ambos campos pulmonares. Pequeños focos de condensación periféricos en lóbulo medio y língula. En el lobulo inferior izquierdo se observa imágenes sugerentes de patrón perilobulillar. Nódulo de 8 mm de diámetro en el segmento basal posterior del lobulo inferior izquierdo, sin cambios significativos. Derrame pleural laminar a derecha. No se observa linfonodos mediastínicos aumentados de tamaño. Corazón de tamaño normal. Nodulos de 12 y 15 mm en la mama derecha.

Impresión:
Pequeños focos de condensación bilaterales periféricos. El diagnóstico diferencial incluye neumonia vs, tromboembolismo pulmonar vs, focos de neumonia organizada. Nodulo pulmonar del lóbulo inferior izquierdo de naturaleza indeterminada.